Informe de TC de tórax

Descripción de hallazgos:
Árbol tráqueo-bronquial principal permeable. Grandes vasos mediastínicos de trayecto y calibre normal. No se observan focos de condensación ni nódulos pulmonares sospechosos. Nódulo cisural derecho con aspecto de un linfonodo. No se observa derrame pleural. No se observan adenopatías mediastínicas. Corazón de tamaño normal. Placas aórticas calcificadas. Estructura ósea sin lesiones. Mastectomía izquierda.

Impresión:
Examen sin hallazgos sugerentes de diseminación en el tórax. Ateromatosis aórtica calcificada.